DESCRIPCIÓN DE HALLAZGOS:
Arbol traqueobronquial principal permeable. Engrosamiento peribronquial central bilateral, asociado a irregularidad de lumenes bronquiales y pequeños diverticulos. Aorta y troncos supraaórticos con múltiples placas de ateroma calcificado. El origen de la arteria subclavia izquierda presenta estenosis no significativa a nivel de su origen. No se visualiza arteria vertebral izquierda. Aorta y grandes vasos mediastínicos de calibre y trayecto conservado. Cámaras cardiacas de amplitud normal. Se observa stent a nivel de la arteria descendente anterior. No se observan linfonodos aumentados de tamaño a nivel mediastínico ni hiliar. No se observan opacidades pulmonares. Nódulo pulmonar sólido no calcificado de 2mm a nivel del segmento lateral del lóbulo medio derecho. Nódulo pulmonar sólido no calcificado de 5mm subpleural a nivel de la unión de los segmentos basal anterior y lateral del lóbulo inferior derecho. No se observa derrame pleural ni neumotórax. Como hallazgo incidental se observa cálculo calcificado de aproximadamente 1 cm a nivel del bacinete vesicular.

IMPRESIÓN:
Dos nódulos pulmonares de aspecto indeterminado. Alteracion difusa de la vía aérea, correlacionar con antecedentes. Ateromatosis cálcica de aorta y troncos supraaórticos. Colelitiasis.